Hallazgos: Adecuada opacificación de la arteria pulmonar y sus ramas. En la rama para el segmento lingular, se identifica un defecto de llene central que dilata el vaso, compatible con un trombo. No se reconoce otros defectos de llene en el árbol arterial pulmonar. Tronco de la arteria pulmonar de 21 mm de diámetro. Corazón de tamaño conservado, con relación VD/VI < 1. No se reconoce derrame pericárdico. Restantes grandes vasos mediastínicos de calibre normal. Placas ateromatosas calcificadas en el arco y aorta descendente. No se observan linfonodos mediastínicos aumentados de tamaño. No se identifica derrame pleural significativo. Vía aérea central permeable. Atenuación inhomogénea del parénquima pulmonar, con áreas de opacidad en vidrio esmerilado bilateral parcheado y algunos pequeños focos más definidos como por ejemplo en ápice del lóbulo superior derecho y en la periferia del lóbulo superior izquierdo. Foco de condensación - atelectasia, en segmentos basales posteriores de los lóbulos inferiores, de mayor magnitud derecha, que realzan de forma homogénea con el uso de contraste. No se reconoce nódulos mayores de 6 mm. Esqueleto torácico sin lesiones infiltrativas evidentes. Hipodensidad difusa del segmento II y III, asociado a la ausencia de visualización de la rama arteria hepática izquierda. Neumoperitoneo y enfisema de las partes blandas de la pared toracoabdominal izquierda. Cambios postquirúrgicos de gastrectomía subtotal.
Impresión: Tromboembolismo pulmonar de aspecto agudo de las ramas segmentarias lingulares, sin signos de sobrecarga ventricular. Hipoperfusión hepática izquierda con ausencia de visualización de la arteria hepática ipsilateral, sugerente de isquemia- infarto. Considerar estudio dirigido. Imagen de condensación - atelectasia bibasales. Algunos focos en vidrio esmerilado en lóbulos superiores, que pueden ser de origen inflamatorio - Infeccioso. Ateromatosis calcificada aórtica. Neumoperitoneo y enfisema de las partes blandas de la pared toracoabdominal izquierda, en contexto postquirúrgico.